TC de tórax

Hallazgos:
Vía aérea principal permeable. No se observa focos de condensación ni nódulos pulmonares. Pequeño quiste aéreo subpleural de 11 mm en el segmento apicoposterior del lóbulo superior izquierdo. No se observa neumotórax. Leve derrame pleural bilateral asociado atelectasia de las porciones posteriores de los lóbulos inferiores. Grandes vasos mediastínicos de calibre normal. Corazón de tamaño normal, no se observa derrame pericárdico. Tampoco se observaron adenopatías. Fractura conminuta con leve desplazamiento de los segmentos óseos del cuerpo de escápula derecha, de los arcos costales posteriores izquierdos 5to al 11º, algunas conminutas, otras levemente desplazadas.

Impresión:
Fracturas escapular derecha y costales posteriores izquierdas, según lo descrito.